Informe de TC de tórax

Hallazgos:
Artefacto de movimiento que degrada la calidad de imagen. Árbol tráqueo-bronquial principal permeable. Dilatación del tronco de la arteria pulmonar, mide 36 mm de eje mayor. Extenso enfisema pulmonar bilateral centrolobulillar y paraseptal, con formación de múltiples bulas, de distribución predominantemente apical y anterior. Se identifica nódulo pulmonar paracisural aplanado, de 15 mm en lóbulo medio derecho y nódulo subpleural de 9 mm ubicado en cara posterior de lóbulo superior derecho. No se observan imágenes de condensación. No se observa derrame pleural. Linfonodos mediastínicos múltiples, menores de 10 mm. Corazón de tamaño normal. Cortes abdominales muestran gran imagen exofitica de forma irregular en riñon derecho, que podria corresponder a un quiste, eventualmente caracterizar con ultrasonido.

Impresión:
Enfisema pulmonar extenso centrolobulillar y paraseptal bilateral. Nódulos pulmonares subpleurales a derecha, de naturaleza indeterminada. Adenopatias mediastínicas. Signos de hipertensión pulmonar.